TOMOGRAFÍA COMPUTADA DE TÓRAX
HALLAZGOS: Aorta torácica elongada, con leve dilatación de la aorta ascendente. Los restantes segmentos de aorta torácica son de calibre normal. Las medidas son: Anillo: 32 x 25 mm. Porción sinusal: 47 mm. Unión sino tubular: 39 mm. Aorta ascendente proximal: 44 mm. Aorta ascendente distal: 38 mm No se observan flap de disección ni signos de hematoma intramural. Algunas placas ateromatosas calcificadas aórticas y de vasos supraaórticos. Elongación de arterias carótidas comunes, con trayecto retro laríngeo bilateral. Dilatación del tronco de la arteria pulmonar, mide hasta 39 mm. Corazón aumentado de tamaño. Calcificaciones en vasos coronarios. Arteria descendente anterior y circunfleja con origen independiente en seno coronario izquierdo. No se observan linfonodos mediastínicos mayores de 10 mm de diámetro menor. Superficies pleurales y pericardio sin alteraciones. Árbol traqueo-bronquial principal permeable. Bronquiectasias del lóbulo medio. No se observan imágenes de condensación. Nódulos calcificados del lóbulo inferior derecho, benignos. Atelectasias subsegmentarias bibasales. Leve enfisema de predominio centrolobulillar y en lóbulos superiores. Porciones visibles del esqueleto torácico sin lesiones traumáticas ni destructivas evidentes. Cambios degenerativos en columna dorsolumbar.
IMPRESIÓN: Examen sin evidencias de disección aórtica. Ateromatosis aortocoronaria y de vasos supraaórticos. Dilatación aneurismática de la aorta ascendente. Dilatación del tronco de la arteria pulmonar. Enfisema pulmonar leve. Cardiomegalia.